Tomografía computada de tórax

Hallazgos:
Aorta de calibre y morfología normal, mide 3,8 cm en la aorta ascendente. Corazón de morfología y tamaño conservado, sin dilatación de cavidades. En especial las aurículas presentan tamaño normal. En las distintas fases de este estudio no se visualizan defectos de llene en las aurículas, ni hallazgos sugerentes de un proceso expansivo. En la región medial de la orejuela se aprecia una pequeña formación hipodensa que no puedo definir con certeza si corresponde a una formación auricular o extra-auricular. Con contraste se observa una leve captación de este. Pericardio de grosor normal. En el territorio vascular pulmonar destaca un defecto de llene en la arteria para el lóbulo inferior derecho compatible con un trombo a este nivel. El tronco de la arteria pulmonar de calibre normal y la relación ventrículo derecho - ventrículo izquierdo es de menor 1. No se observan focos de condensación. Bandas atelectásicas basales bilaterales. Dos nódulos en vidrio esmerilado en el lóbulo superior derecho, de 1,5 y 1,2 cm.

Impresión:
Examen sin hallazgos categóricos de una neoplasia cardiaca. La pequeña formación descrita en relación a la aurícula pudiese corresponder a un receso o una lesión intra-auricular. Se sugiere realizar estudio gatillado para mejor caracterización de la pared auricular. Hallazgos compatibles con tromboembolismo pulmonar. Nódulos en vidrio esmerilado en el segmento apical del lóbulo superior derecho que se sugiere controlar.